TC de tórax
Hallazgos: Tráquea y bronquios fuente permeables. Adenopatías cervicales inferiores, mediastínicas e hiliares derechas, en el hilio derecho dispuestas en conglomerados, lo que se asocia a imagen de partes blandas de aspecto infiltrativo que compromete el segmento anterior del lóbulo superior derecho, en relación íntima con las estructuras broncovasculares, con severa disminución e irregularidad del calibre del lumen del bronquio y de la arteria segmentaria. El parénquima adyacente presenta condensación, atelectasia y engrosamiento septal. Nódulo pulmonar sólido de 7 mm en el segmento apicoposterior del lóbulo superior izquierdo (previamente medía 4 mm). No se observa derrame pleural ni neumotórax. Grandes vasos mediastínicos de trayecto y calibre conservados. Corazón de tamaño normal. Reservorio de quimioterapia con catéter con extremo en tronco venoso braquicefálico izqueirdo.
Impresión diagnóstica: Adenopatías cervicales inferiores, mediastínicas e hiliares derechas, con conglomerado en la región hiliar derecha y compromiso infiltrativo del segmento anterior del lóbulo superior derecho según lo descrito. Nódulo pulmonar sólido del lóbulo superior izquierdo de mayor tamaño que en examen previo.